Hallazgos: Ausencia quirúrgica del bronquio lobar superior derecho. Ocupación y oclusión con contenido hipodenso de los bronquios fuente derecho y para el lóbulo medio, con escasa representación bronquial hacia distal e imagen de condensación del lóbulo medio e inferior derecho. Las múltiples bronquiectasias del campo pulmonar derecho en control actual se observan también ocupadas por contenido. Persiste la colección hidroaérea en el aspecto posterior del campo pulmonar derecho, que no ha variado significativamente. En campo pulmonar izquierdo se observan numerosos pequeños focos de relleno alveolar y en vidrio esmerilado de distribución predominante peribronquial, algunos de morfología algo nodular, los cuales han aumentado levemente, siendo de mayor cuantía en el lóbulo inferior y superior. Discreto retículo subpleural del lóbulo inferior izquierdo. Engrosamiento pleuroapical izquierdo, de aspecto secuelar. No se observa derrame pleural significativo a izquierda. Discreto engrosamiento pericárdico, sin derrame. Corazón de tamaño normal. Extensas calcificaciones en vasos coronarios. Grandes vasos mediastínicos de trayecto y calibre normales. Tronco la arteria pulmonar de 27 mm. Aorta torácica discretamente aumentada de calibre en su segmento ascendente, mide hasta 41 mm. Placas calcificadas parietales aórticas y en vasos supraaórticos. Linfonodos periesofágico de 8 mm, sin cambios. En este estudio sin contraste no identifico linfonodos mediastínicos mayores de 10 mm. Ha aparecido una lesión ósea lítica en el cuerpo vertebral de T10. También se observan lesiones óseas de similares características en el cuerpo vertebral de L2. Esclerosis del aspecto anterior de los arcos costales posteriores desde la segunda a la novena costilla derechas, hallazgos posiblemente en contexto secuelar.
Impresión diagnóstica: Imagen de condensación del lóbulo medio e inferior derecho, asociado a ocupación del bronquio fuente derecho hacia distal. Focos de relleno alveolar y en vidrio esmerilado en campo pulmonar izquierdo de posible origen inflamatorio - Infeccioso. También considerar dentro de las posibilidades, enfermedad pulmonar intersticial. Lobectomía superior derecha, con imagen persistente de colección hidroaérea en el aspecto posterior del pulmón remanente. Ateromatosis aortocoronaria y de vasos supraaórticos. Han aparecido lesiones líticas en cuerpos vertebrales dorsales y lumbares, de naturaleza indeterminada. Dado antecedentes de neoplasia considerar estudio dirigido por posibles implantes secundarios.